Informe de TC de tórax
Antecedentes: Cáncer de pulmón en quimioterapia. Se compara con tomografía del 20 de enero de 2019.
Hallazgos: Vía aérea principal permeable, con engrosamiento difuso las paredes bronquiales y disminución de calibre del diámetro transverso de la tráquea dada 9 mm, medido a la altura de las clavículas. Se han resuelto casi completamente las opacidades en vidrio esmerilado del lóbulo superior derecho, descritas en examen previo. Las masas principales del pulmón derecho permanecen estables en tamaño, la del lóbulo medio, mide 39 x 23 mm y en la del lóbulo inferior derecho 22 x 28 mm, presenta un área de menor densidad de aspecto necrótico. Tampoco hay cambios significativos en la opacidad focal subsólido de retráctil del segmento tórax del lóbulo inferior izquierdo. Enfisema pulmonar paraseptal y centrolobulillar leve. No se observa derrame pleural ni adenopatías. Grandes vasos mediastínicos permeables y de calibre normal, con calcificaciones parietales aórticas. No se observaron adenopatías. Sin lesiones óseas de carácter agresivo.
Impresión: Resolución de las opacidades en vidrio esmerilado del lóbulo superior derecho. Resto del estudio sin cambios significativos.